Informe de TC de tórax
Hallazgos: Tráquea y bronquios principales permeables y de calibre normal. Pequeños divertículos en tráquea y bronquios principales. Múltiples nódulos y micronódulos de distribución aleatoria difusa y bilateral, que impresiona no presentar cambios significativos respecto al estudio previo. No se observa condensación, derrame pleural ni neumotórax. Tejido tímico remanente sin variación. No se observa linfonodos mediastínicos mayores a 10 mm. Grandes vasos mediastínicos de trayecto normal. La arteria pulmonar de 27 mm. Corazón de tamaño normal. Sin derrame pericárdico. Clip metálico cervical anterior derecho. Esqueleto torácico sin lesiones infiltrativas.
Impresión diagnóstica: Nódulos y micronódulos de distribución miliar compatible con metástasis, sin cambios respecto a estudio del 04/12/2018